HALLAZGOS:
Adecuado contraste de la arteria pulmonar y sus ramas, no se observaron defectos de llenado que sugieran trombos. Tronco arterial pulmonar de calibre normal. Corazón de tamaño normal, no se observa derrame pericárdico. Aorta torácica permeable, con algunas placas de ateroma parcialmente calcificadas parietales aórticas y en troncos supraaórticos. Dilatación de aorta ascendente, mide 42 mm. No se observaron adenopatías. Sonda enteral avanzada a estómago. Signos de edema del tejido adiposo de la pared torácica anterior, en relación a la posición en prono. No se observa neumotórax. Leve derrame pleural derecho. Vía aérea principal permeable. Tubo traqueal a 37 mm de la carina. Dilatación bronquial cilíndrica difusa bilateral. Focos de condensación que comprometen las regiones anteriores de los lóbulos superiores, otros focos más pequeños periféricos en los segmentos posteriores de dichos lóbulos y segmento lateral del lóbulo medio. Imágenes en vidrio esmerilado adyacentes a los focos de condensación y extenso vidrio esmerilado peribroncovascular en los lóbulos inferiores, donde además se observa un patrón nodular peribronquiolar difuso. Sin lesiones óseas de carácter agresivo. Catéter central periférico izquierdo con extremo distal en vena braquiocefálica izquierda. Ascenso de la cúpula frénica derecha. En adquisición contrastada en fase venosa de muslos no se observa trombos en las venas profundas. Enfermedad ateromatosa calcificada arterial de extremidades inferiores, no impresiona estenosis significativa.

IMPRESIÓN DIAGNÓSTICA:
Sin evidencias de tromboembolismo pulmonar ni TVP de muslos. Extensa neumonía multifocal bilateral asociada a patrón nodular en lóbulos inferiores de aspecto infeccioso, patrón atípico para Covid 19. Dilatación de aorta ascendente. Ateromatosis aórtica. Leve derrame pleural derecho.